Tomografía computada de tórax
Hallazgos: Vía aérea principal permeable. Secreciones en el lumen de la tráquea. No se observa focos de condensación. Persisten sin cambios los pequeños nódulos pulmonares bilaterales. Contornos pleurales y pericárdicos sin alteraciones. Corazón de tamaño no normal. No se observa derrame pericárdico. Grandes vasos de calibre y trayecto conservado. Aorta con calcificaciones parietales. No se observan adenopatías hiliares ni mediastínicas. Esqueleto torácico sin lesiones traumáticas ni agresivas. Espondilosis dorsal. Reservorio de quimioterapia pectoral derecho, con extremo distal del catéter en aurícula derecha. Pequeños nódulos hipodensos tiroideos.
Impresión: Nódulos pulmonares bilaterales, estables. Ateromatosis aórtica.